Hallazgos:
Tráquea y bronquios principales de calibre conservado y permeables, con leve desplazamiento de su tercio medio a derecha. Arco aórtico de calibre conservado con algunas placas de ateromatosis cálcica. Tronco de arteria pulmonar de calibre conservado. Enfisema centrolobulillar y paraseptal. Focos de condensación periféricos bilaterales, mayor a derecha, asociados a bronquiolos dilatados y distorsionados. Atelectasia cicatricial del segmento apical del lobulo superior derecho, con agrupación de estructuras bronquiales dilatadas. Densidades reticulares corticales en ambos pulmones asociadas a bronquioloectasias por tracción, compatibles con fibrosis. Escasas zonas de panalización. No se observa derrame pleural ni neumotórax.

Impresión diagnóstica:
Enfisema pulmonar asociado a elementos de fibrosis cortical. Los focos de condensación del los lobulos superiores pueden corresponder a neumonia organizada. Atelectasia cicatricial del segmento apical del lobulo superior derecho.